INFORME DE TC DE TÓRAX
DESCRIPCIÓN DE HALLAZGOS: Árbol tráqueo-bronquial principal permeable. Pulmones adecuadamente insuflados, sin imágenes de condensación. Nódulos de 4 mm en el segmento lingular (imagen 67). Y otro de 3 mm en el segmento superior del lóbulo inferior derecho (imagen 69), sin variaciones. Pequeña banda atelectásica subsegmentaria lingular. Superficies pleurales y pericardio sin alteraciones. Corazón de tamaño normal. Grandes vasos mediastínicos de trayecto y calibre normales. No se observan linfonodos mayores a 10 mm. Reservorio subcutáneo pectoral derecho, con catéter en extremo distal de vena cava superior. Esqueleto torácico sin lesiones destructivas evidentes. Tiroides de aspecto normal.
IMPRESIÓN: Pequeños nódulos pulmonares de aspecto indeterminado, sin cambios respecto a estudio previo.